TC de tórax
Descripción de hallazgos: Examen técnicamente adecuado, con buena opacificación de la arteria pulmonar y sus ramas. No se observan defectos de llene en el árbol arterial pulmonar compatibles con trombos. Dilatación del tronco arterial pulmonar y sus ramas, mide 46 mm de diámetro. Aumento del tamaño cardíaco a expensas principalmente de la aurícula derecha. Relación VD/VI menor a 1. Resto de los grandes vasos mediastínicos de pared de calibre conservados. Ateromatosis aórtica calcificada. No se observan linfonodos hiliares ni mediastínicos aumentado de tamaño. Superficies pleurales y pericardio sin alteraciones. Árbol traqueo-bronquial principal permeable. Pulmones adecuadamente insuflados. Tenues opacidades en vidrio esmerilado bilaterales. No se observa foco de condensación categóricos. No se identifican nódulos de aspecto sospechoso. Atelectasias subsegmentarias bibasales. Esqueleto torácico sin lesiones traumáticas ni infiltrativas evidentes. Cambios degenerativos de la columna dorsolumbar.
Impresión: Examen sin evidencias de tromboembolismo pulmonar. Opacidades en vidrio de la bilaterales, probablemente como signo de edema pulmonar. Signos de hipertensión pulmonar. Acentuada cardiomegalia, a expensa principalmente en la aurícula derecha. Ateromatosis calcificada aórtica.